TC DE TÓRAX

HALLAZGOS:
Examen adecuado, con aceptable opacificación de la arteria pulmonar y sus ramas. Defectos de llene central en el árbol arterial pulmonar que compromete las ramas para el lóbulo superior izquierdo, lóbulo medio, y posiblemente segmentos basales del lóbulo inferior derecho, compatibles con trombos. Tronco de la arteria pulmonar de 26 mm de diámetro. Corazón globalmente aumentado tamaño, con relación VD/VI < 1. Grandes vasos mediastínicos sin alteraciones evidentes. Linfonodos mediastínicos aumentado de tamaño hasta 13 mm en el eje corto, el grupo sub aórtico. Moderado derrame pleural bilateral, mayor a derecha. No se observa derrame pericárdico. Árbol traqueo-bronquial principal permeable. Atelectasias segmentarias bibasales y el segmento lateral del lóbulo medio, con opacidades en vidrio esmerilado de distribución gravitatoria en ambas bases pulmonares, lóbulo medio y língula. No se observan nódulos de carácter sospechoso. Esqueleto torácico sin lesiones traumáticas ni infiltrativas evidentes.

IMPRESIÓN:
Trombo aspecto agudo que compromete las ramas para el lóbulo superior izquierdo, lóbulo medio y posiblemente lóbulo inferior derecho, sin signos de sobrecarga ventricular. Condensaciones atelectásicas y focos de relleno alveolar en lóbulos inferiores. Adenopatías mediastínicas, de carácter inespecífico. Edema pulmonar. Moderado derrame pleural bilateral, mayor a derecha. Cardiomegalia.